Descripción de hallazgos: Reservorio de quimioterapia pectoral derecho, con extremo distal en la vena cava superior. Árbol traqueo-bronquial principal permeable. Patrón micronodular peri linfático de predominio basal, asociado a algunas calcificaciones, sin cambios significativos. No han aparecido otros nódulos. Persisten finas calcificaciones pulmonares ramificadas de predominio basal, sin variaciones. No se observan linfonodos mediastínicos ni hiliares mayores de 10 mm. Esqueleto torácico sin lesiones traumáticas ni destructivas evidentes. Resto del estudio sin cambios.
Impresión diagnóstica: Sin evidencia de diseminación torácica, y sin cambios significativos respecto a control previo.